TOMOGRAFÍA COMPUTADA DE TÓRAX
HALLAZGOS: Cambios postquirúrgicos de reemplazo valvular aórtico y de aorta torácica ascendente. No identifico filtración del medio de contraste en relación los sitios de anastomosis ni en torno a la prótesis de aorta ascendente. Tampoco se observan signos de trombosis. Pequeña de saliente de perfil hacia el aspecto posterior del seno no coronario, hallazgo que puede corresponder a leve dilatación aneurismática o a un seno de mayor profundidad. Leve cantidad de líquido y burbujas aéreas en torno a la aorta ascendente y en situación retroesternal, algo mayor de lo habitual según antecedentes quirúrgicos. Normal apertura de los componentes valvulares protésicos. Vasos coronarios de origen habitual y permeables. Esternotomía con afrontamiento su planos, sin signos categóricos consolidación inicial. Suturas de esternotomía continuas. Solución de continuidad del plano dermo-epidérmico, aumento de atenuación del tejido celular subcutáneo y leve cantidad de enfisema suprayacente a la esternotomía, sin definir colecciones propiamente tales. Leve derrame y engrosamiento pericárdico. Moderado derrame pleural izquierdo y mínimo derecho, con densidad líquida y sin signos de loculación. Corazón de tamaño normal, con signos de hipertrofia ventricular izquierda. La pared septal mide 13,5 mm. No se aprecian trombos endocavitarios. En recontrucciones en cine se observa movimiento paradojal del septo interventricular. Tronco de la arteria pulmonar de calibre normal, mide 24 mm. Vía aérea central principal permeable. No aprecio focos de condensación. Atelectasias subsegmentarias basales derechas y parcial del lóbulo inferior izquierdo. Discreto engrosamiento liso de los septos de aspecto congestivo. Adenopatía paratraqueal inferior derecha, similar a estudio previo. Esqueleto torácico sin lesiones agresivas evidentes.
IMPRESIÓN: Control de reemplazo valvular aórtico y aorta ascendente. Colección líquida y burbujas de gas en mediastino anterior y periaórticas, algo mayor a lo esperable acorde al tiempo de evolución (28 días post quirúrgico)). Considerar proceso inflamatorio infeccioso sobreagregado. Imagen adyacente al plano valvular aórtico, que puede corresponder a pequeña dilatación aneurismática, por lo que se sugiere controlar. Discretos signos de congestión pulmonar. Signos de hipertrofia del VI y movimiento septal paradojal. Solución de continuidad del plano dermo-epidérmico, cambios de aspecto inflamatorio y enfisema del celular subcutáneo de la pared torácica anterior por sobre el sitio esternotomía. Moderado derrame pleural izquierdo y mínimo derecho. Leve derrame pericárdico. Adenopatía paratraqueal inferior derecho, sin cambios.